Informe de TC de tórax
Antecedentes clínicos de poliadenopatías. Hallazgos. Tráquea y bronquios de calibre normal, permeables. No se identifica lesiones nodulares pulmonares ni áreas de condensación. Superficies pleurales lisas, sin derrame. Corazón de tamaño normal. Arteria pulmonar de calibre conservado. Aorta de calibre y trayecto normales. Persistencia de vena cardinal antero-superior izquierda, que drena en la vena cava superior derecha. Leve menor desarrollo de vena braquiocefálica izquierda. Adenopatías retropectorales y axilares bilaterales de hasta 37 mm. Adenopatías retrocrurales de 8 mm. Linfonodos supraclaviculares bilaterales de hasta 6 mm. No se observa lesiones óseas destructivas.
Impresión: Adenopatías axilares, retropectorales, retrocrurales y supraclaviculares bilaterales, que pueden estar en contexto de síndrome linfoproliferativo.